TC de tórax

Descripción de hallazgos:
Árbol traqueo-bronquial principal permeable. No se identifican foco de condensación. Pequeño granuloma en el segmento posterior del LSD, mide 3 mm (imagen 63). No se observan nódulos sospechosos Opacidades lineales bibasales inespecíficas. Atelectasias subsegmentarias del segmento lateral del lóbulo medio. Superficies pleurales y pericardio sin alteraciones. Corazón de tamaño normal. Grandes vasos mediastínicos de trayecto y calibre normales. Ateromatosis cálcica del arco aórtico. Múltiples adenopatías mayores de 10 mm en los grupos ganglionares subaórtico, paraaórtico, paratraqueales inferiores bilaterales, la de mayor tamaño mide 17 mm y se ubica en el grupo subaórtico. Adenopatías cervicales inferiores bilaterales de hasta 13 mm. En la región cervical inferior derecha se observa una imagen de partes blandas adyacente a la carótida común de 30 x 22 mm que se asocia a estenosis de la vena yugular interna y puede corresponder a adenopatías confluentes. Esqueleto torácico sin lesiones traumáticas ni destructivas. Lesión hipodensa en T9 con aspecto de un hemangioma.

Impresión:
Múltiples adenopatías mediastínicas, posiblemente de origen metastásico de primario conocido. Adenopatías cervicales inferiores.